TC de tórax
Hallazgos: Árbol tráqueo-bronquial principal permeable. Grandes vasos mediastínicos de trayecto y calibre normal. Densidades reticulares intralobulillares y vidrio esmerilado, de predominio periférico y en los lóbulos inferiores, sin cambios. Pequeños nódulos calcificados de aspecto residual en ambos lobulos superiores. Nódulo periférico de 2 mm de diámetro en el segmento basal anterior del LID, sin cambios No se observa derrame pleural. No se observa linfonodos mediastinicos aumentados de tamaño. Corazón de tamaño normal.
Impresión: Pequeño nódulo pulmonar de naturaleza indeterminada en el lobulo inferior derecho, sin cambios. Compromiso intersticial cortical en ambos lobulos inferiores de carácter inespecifico.